TOMOGRAFÍA COMPUTADA DE TÓRAX

ANTECEDENTES CLÍNICOS:
Cáncer de mama derecho, etapificación. No se cuenta con exámenes previos.

DESCRIPCIÓN DE HALLAZGOS:
Vía aérea principal permeable. Leve dilatación bronquial en los lóbulos inferiores. No se observa focos de condensación ni nódulos pulmonares. Tenue vidrio esmerilado difuso en los lóbulos inferiores, inespecífico. No se identifica derrame pleural. Grandes vasos mediastínicos permeables y de calibre normal. Corazón de tamaño conservado, no se observa derrame pericárdico. Linfonodos hiliares y mediastínicos de tamaño normal. Masa hipodensa mamaria derecha de aproximadamente 6,8 cm en el eje mayor el plano axial, bien delimitada, posiblemente necrótica, que se acompaña de otro nódulo más pequeño de similares características caudal, que alcanza el plano muscular, de aproximadamente 28 mm y de adenopatías axilares y retropectorales ipsilaterales con densidad heterogénea de hasta 29 mm. Foco esclerótico en cuerpo vertebral dorsal T6, que por su densidad es compatible con foco de enostosis. No se observa lesiones óseas destructivas.

IMPRESIÓN:
Masa mamaria derecha, con lesión satélite ipsilateral y adenopatías axilares y retropectorales ipsilaterales. Algunas bronquiectasias bibasales.